Hallazgos:
Árbol tráqueo-bronquial principal permeable. No se observa imágenes de condensación. Nódulo sólido de 3 mm en el segmento medial del lóbulo medio. Atelectasias subsegmentarias en lóbulo inferior derecho. No se observa derrame pleural. Linfonodo paracardiaco aumentado de tamaño, con diámetro de 6 mm. Corazón de tamaño normal. Derrame pericárdico de escasa cuantía. Grandes vasos mediastínicos de trayecto y calibre normales.

Impresión:
Nódulo sólido del lóbulo medio de naturaleza indeterminada. Linfonodo paracardiaco levemente aumentado de tamaño.